TC de tórax
Hallazgos: Vía aérea principal permeable. No se observa focos de condensación ni nódulos pulmonares, salvo un nódulo ovalado subpleural de 4 mm en el segmento basal posterior del lóbulo inferior izquierdo, con aspecto de linfonodo intrapulmonar. Opacidades reticulares subpleurales en los lóbulos inferiores, sin bronquiectasias por tracción ni panal, que persisten en adquisición en prono. Superficie pleural lisa, no se observa derrame. Grandes vasos mediastínicos permeables y de calibre normal, algunas calcificaciones parietales aórticas y en el origen de los troncos supraaórticos. Corazón de tamaño normal. No se observa derrame pericárdico. Calcificaciones en el trayecto de las arterias coronarias. No se identificaron adenopatías ni lesiones óseas de carácter agresivo. Signos de daño hepático crónico. Cálculos calcificados en el lumen vesicular.
Impresión diagnóstica: Sin evidencias de diseminación torácica. Signos de enfermedad pulmonar intersticial, con patrón indeterminado para neumonía intersticial usual. Ateromatosis aortocoronaria. Colelitiasis.